TC de tórax
Descripción de hallazgos: Vía aérea principal permeable. El nódulo subpleural del lóbulo medio ha aumentado de tamaño, actualmente mide 30 mm (antes 13 mm). El nódulo de 5 mm del segmento superior del lóbulo inferior derecho con una calcificación central (imagen 76), ha aumentado de tamaño (antes 3 mm). Nódulo del segmento basal lateral del lóbulo inferior derecho de 4 mm, sin cambios significativos (imagen 110). Cambios post-quirúrgicos del segmento apicoposterior del lóbulo superior izquierdo. No se observa derrame pleural. No se observan adenopatías mediastínicas. Gran hernia hiatal, sin cambios. No se observan lesiones óseas destructivas en este examen.
Impresión: Nódulos pulmonares de aspecto secundario, de mayor tamaño con respecto a examen previo.